TC de tórax
Hallazgos: Se logra adecuado contraste a nivel de arteria pulmonar y ramas segmentarias. No se observa defectos de llene sugerentes de trombos. Arteria pulmonar a nivel de la bifurcación de calibre normal, mide 23 mm. Aorta de calibre normal. Cámaras cardiacas de tamaño normal, con relación VD/VI menor a 1. Calcificación del anillo mitral. Mínima cantidad de líquido pericárdico. Árbol tráqueo-bronquial principal permeable. No se observa focos de condensación. Mínimo enfisema centrolobulillar. Múltiples pequeños nódulos en vidrio esmerilado, ya presentes en examen previo, el mayor mide 5 mm ubicado en el segmento lateral del lóbulo medio (imagen128). Pequeñas bandas atelectásicas en el lóbulo inferior derecho. No se observa derrame pleural. No se observa linfonodos mediastínicos aumentados de tamaño. No se observa lesiones infiltrativas del esqueleto óseo. Hernia hiatal, con ascenso del fondo gástrico al tórax.
Impresión: Examen negativo para tromboembolismo pulmonar. Pequeños nódulos pulmonares en vidrio esmerilado, sin cambios, de origen indeterminado. Enfisema pulmonar leve. Hernia hiatal.